Informe de TC de tórax
Descripción de hallazgos: Árbol tráqueo-bronquial principal permeable. Grandes vasos mediastínicos de trayecto y calibre normal. Pulmones bien insuflados, sin imágenes de condensación. Nódulo de estructura poligonal en la cisura menor, compatible con linfonodo intrapulmonar. No se observa derrame pleural. No se observa linfonodos mediastínicos aumentados de tamaño. Corazón de tamaño normal. Masa paravertebral izquierda inferior de aspecto agresivo que infiltra el plano muscular, óseo y se introduce al canal raquideo por el agujero foraminal. Mide 6.7 x 5.4 cm
Impresión: Masa paravertebral izquierda de aspecto neoplásico.